Informe de TC de tórax

Hallazgos:
Tráquea y bronquios permeables, de calibre normal. Parénquima pulmonar de estructura normal. Nódulos de 2-3 mm. en segmento basal posterior del lóbulo inferior izquierdo. No se observa derrame pleural. Grandes vasos de trayecto y calibre conservado. Corazón de tamaño normal. Pericardio sin alteraciones. Linfonodos hiliares levemente aumentados de tamaño. Esófago moderadamente distendido, con líquido y gas en su interior. Su pared es de grosor normal. No se identifican lesiones óseas.

Impresión:
Pequeño nódulo pulmonar izquierdo de naturaleza indeterminada.